Hallazgos: Vía aérea principal permeable. No se observa focos de condensación. Persisten cuatro nódulos pulmonares bilaterales, el mayor de 5 mm en el segmento apical del lóbulo superior derecho, que no han variado significativamente de tamaño respecto examen previo (imágenes 34, 54, 102 y 136). No han aparecido nuevos nódulos. No se observa derrame pleural. Grandes vasos mediastínicos permeables y de calibre normal. Corazón de tamaño normal. No se observa derrame pericárdico. Linfonodos mediastínicos de tamaño normal. No se observa adenopatías hiliares ni axilares. Esqueleto torácico sin lesiones destructivas.
Impresión: Pequeños nódulos pulmonares bilaterales de naturaleza indeterminada, estables en número y tamaño.